Informe de TC de tórax

Descripción de hallazgos:
Examen técnicamente adecuado, con buena opacificación de arteria pulmonar y sus ramas. No se observan defectos de llene en el árbol arterial pulmonar compatible con trombos. Algunas ramas segmentarias de lóbulos inferiores son de pequeño calibre. Tronco de la arteria pulmonar de 32 mm de diámetro. Cardiomegalia a expensas de cámaras cardíacas izquierdas. Relación VD/VI < 1. Placas calcificadas parietales coronarias. No se observan adenopatías mediastínicas. Pericardio sin alteraciones. Árbol traqueo bronquial principal permeable. Escaso enfisema centrolobulillar bilateral. Opacidades alveolares mal delimitadas asociado a bandas parenquimatosas pulmonares derechas y retracción pleural y broncovascular, especialmente del lóbulo medio y lóbulo inferior derecho, compatible con evolución de infarto pulmonar descrito en examen previo. Leve engrosamiento del intersticio axial y periférico. No se identifica derrame pleural. No se observan lesiones óseas traumáticas ni destructivas.

Impresión diagnóstica:
Examen sin evidencias de tromboembolismo pulmonar actual. Cardiomegalia, a expensas de cavidades izquierdas. Aumento de diámetro del tronco de la arteria pulmonar. Signos de edema intersticial. Leve enfisema pulmonar. Secuelas de infarto pulmonar derecho. Ateromatosis coronaria.